TC de tórax
Hallazgos: Árbol traqueobronquial principal permeable. Pulmones sin imágenes de condensación ni nódulos. Opacidades reticulares subpleurales del segmento apical de lóbulo superior derecho, sin cambios. Cisura accesoria en el lóbulo medio. Pequeña imagen lineal con densidad líquida pleural basal lateral izquierda, que no ha variado respecto a examen previo, posiblemente residual. Corazón de tamaño normal. Grandes vasos mediastínicos de calibre normal. Linfonodos axilares bilaterales aumentados de tamaño de hasta 22 mm a derecha. Esqueleto torácico sin lesiones de aspecto agresivo.
Impresión diagnóstica: Adenopatías axilares.